Antecedentes: Cáncer de mama. Termino de terapia con quimioterapia. No se cuenta con exámenes previos para comparar.
Hallazgos: Vía aérea principal permeable. No se observan imágenes de condensación ni nódulos pulmonares. Atelectasia lineal basal derecha. Superficies pleurales sin alteraciones. Pericardio fino. Corazón de tamaño normal. Grandes vasos mediastínicos de trayecto y calibre habitual. Tronco de la arteria pulmonar de 22 mm de diámetro. No se observan linfonodos mediastínicos aumentados de tamaño. Linfonodo axilar izquierdo calcificado de 8 mm. Espondilosis dorsal. No se observan lesiones óseas traumáticas ni destructivas en el esqueleto torácico. Reservorio de quimioterapia en zona pectoral derecha con catéter venoso central en vena cava superior. Signos postquirúrgicos de mastectomía total izquierda.
Impresión: No se observa signos de diseminación de primario conocido en el tórax.